TC de tórax

Descripción de hallazgos:
Aorta torácica levemente elongada y de calibre conservado en todos sus segmentos. No se observa flap de disección, hematomas, áreas de estenosis ni aneurismas. Pequeñas placas de ateroma parcialmente calcificadas en aorta descendente. Tronco de la arteria pulmonar de calibre normal, mide 23 mm de diámetro. Grandes vasos mediastínicos también presentan calibre y trayecto normales. Origen de arteria tirocervical izquierda en arco aórtico como variante. Catéter PICC line derecho con el extremo distal en la aurícula derecha. Corazón de tamaño normal. Moderado derrame pericárdico, que alcanza un espesor de 12 mm, de similar cuantía. Moderado derrame pleural bilateral, que impresiona de leve menor cuantía. No se observan linfonodos mediastínicos ni hiliares aumentados de tamaño. Árbol traqueo-bronquial principal permeable. Engrosamiento de las paredes bronquiales. No se observa imágenes de condensación. Tenue vidrio esmerilado en aspecto declive de lóbulos superiores. Atelectasia completa del lóbulo inferior izquierdo y parcial del lóbulo inferior derecho, presentes en estudio previo. También se identifican atelectasias subsegmentarias en língula y lóbulo medio. Esqueleto torácico sin lesiones de carácter agresivo. Espondilosis dorsal. Leve edema del tejido celular subcutáneo torácico bilateral. Nódulos tiroideos bilaterales, el mayor de 14 mm a derecha. Cálculo vesicular parcialmente calcificado de 38 mm, sin cambios. Riñón derecho disminuido de tamaño con cicatrices, quistes simples renales bilaterales y cálculos puntiformes renales derechos sin cambios.

Impresión:
Sin evidencia de lesión aórtica aguda. Ateromatosis aórtica leve. Moderado derrame pericárdico, de similar cuantía. Signos de congestión intersticial asociado a moderado derrame pleural bilateral de leve menor cuantía, que determina atelectasia completa del LII y parcial del LID. Nódulos tiroideos bilaterales.